TC de tórax

Descripción de hallazgos:
Aorta torácica de calibre y trayecto conservados. Extensa enfermedad ateromatosa caracterizada por múltiples placas hipodensas parcialmente calcificadas, algunas ulceradas. Estenosis menor del 50% en la emergencia de la AC común izquierda. No se identifican flaps de disección, hematomas intramurales, úlceras penetrantes ni pseudoaneurismas. Incidentalmente se observa estenosis de la arteria renal izquierda proximal, cercana a 70%, con menor realce del parénquima renal ipsilateral. Tronco de la arteria pulmonar de 21 mm de diámetro. Corazón de tamaño normal, con paredes miocárdicas engrosadas. Extensa ateromatosis coronaria. No se identifican linfonodos mediastínicos mayores de 10 mm. Superficies pleurales y pericárdicas sin alteraciones. Árbol traqueo-bronquial principal permeable. Trazas de enfisema centroacinar de predominio apical. Quiste del espacio aéreo de 15 mm en el segmento lateral del lóbulo medio. Algunas zonas geográficas de menor atenuación, una en el segmento medial del lóbulo medio y otras en los segmentos basales del lóbulo inferior izquierdo. Nódulo sólido de 9 mm de la periferia del segmento basal posterior, de contorno irregular y con broncograma aéreo. Esqueleto torácico sin lesiones agresivas. Espondilosis y osteocondrosis dorsal.

Impresión diagnóstica:
Extensa enfermedad ateromatosa aórtica con placas complejas, algunas ulceradas. No se observan signos de enfermedad aórtica aguda. Ateromatosis coronaria. Nódulo pulmonar basal izquierdo de aspecto determinado. Se recomienda controlar. Estenosis de la arteria renal izquierda con hipoperfusión renal secundaria.